TOMOGRAFÍA COMPUTADA DE TÓRAX

HALLAZGOS:
Aorta torácica de calibre y trayecto normal, el anillo valvular aórtico mide 28 mm, la porción sinusal 40 mm y la unión sino-tubular 32 mm. El tronco de la arteria pulmonar mide 30 mm y la aorta ascendente 37 mm. Arco aórtico mide 36 mm de diámetro transverso y la aorta descendente 32 mm de diámetro. Origen convencional de los troncos supraaórticos, que no muestran alteración en su segmento evaluado. Arteria coronaria de origen habitual, sin lesiones significativas proximales. Calcificación leve en coronaria derecha, izquierda y arteria descendente anterior izquierda. No se observan defectos de llene compatibles con trombos o disección. Vasos supraórticos de trayecto y calibre normal. Anastomosis en tercio medio de la aorta descendente, sin cambios. La prótesis de aorta descendente presenta una acodadura sin estenosis significativa ni cambios en comparación con examen previo. Casi inmediatamente distal a la acodadura por su cara posterior, emerge by-pass aorto-femoral izquierdo el que está permeable en su segmento proximal. Corazón de tamaño normal, con relación VD/VI <1. Pericardio sin alteraciones con pequeña cantidad de líquido pericárdico. Tráquea y bronquios principales permeables. Pulmones bien insuflados con pequeña atelectasia subsegmentaria basal izquierda. Superficies pleurales sin alteraciones. No se observan linfonodos mediastínicos mayores de 10 mm. No se observan lesiones óseas traumáticas ni destructivas. Pequeña hernia hiatal por deslizamiento.

IMPRESIÓN:
Control de disección aórtica operada sin evidencia de dilatación ni estenosis en aorta torácica. Leve calcificación aórtica y coronaria.